HALLAZGOS:
Tubo endotraqueal bien posicionado. Línea venosa central en vena cava superior Catéter de hemodialisis insinúandose en vena cava superior Sonda enteral bien posicionada. Árbol tráqueo-bronquial principal permeable. Focos de condensación multifocales que comprometen los lóbulos superiores e inferiores de ambos pulmones. Derrame pleural bilateral extenso. Atelectasia pasiva de los lóbulos inferiores. Múltiples linfonodos mediastínicos, el mayor de ellos paratraqueal derecho de 9 mm. Corazón aumentado de tamaño. Válvula mitral con calcificaciones. Derrame pericardico de moderada cuantía. Arteria pulmonar dilatada (3.5 cms). Aorta con extensas calcificaciones parietales

IMPRESIÓN DIAGNÓSTICA:
Focos de condensación multifocales. Derrame pleural bilateral Signo de hipertensión pulmonar